Informe de TC de tórax

Antecedentes clínicos:
Bronquitis aguda.

Hallazgos:
Tráquea y bronquios permeables. Leve engrosamiento bronquial, pequeñas opacidades peribronquiales y centrolobulillares en el segmento lateral del lóbulo medio. No se observan focos de condensación o nódulos mayores de 5 mm. No se observa derrame pleural. Aorta torácica y arteria pulmonar de calibre conservado. Placas de calcio en la pared aórtica. Corazón de tamaño normal. No se observan adenopatías hiliares o mediastínicas. Estructura ósea sin lesiones destructivas o infiltrativas.

Impresión:
Leves cambios inflamatorios bronquiales, peribronquiales y de la vía aérea distal en el lóbulo medio.